Antecedentes: Seminoma operado.
Descripción de hallazgos: Tráquea y bronquios principales permeables. Estructuras vasculares mediastínicas de trayecto y calibre normales. No se observa linfonodos mediastínicos aumentados de tamaño. Escaso remanente tímico en mediastino anterior. Corazón de tamaño normal. Pericardio fino. No se observan nódulos pulmonares sospechosos.
Impresión: Control seminoma operado, sin evidencia de diseminación intratorácica.